Tomografía computada de tórax
Hallazgos: Tráquea y bronquios principales permeables. No se observa imágenes de condensación ni nódulos pulmonares sospechosos. Finas bandas atelectásicas en lóbulos inferiores. Superficies pleurales sin alteraciones. Corazón aumentado tamaño. Leve a moderado derrame pericárdico. Grandes vasos mediastínicos de calibre y trayecto conservados. Ateromatosis calcificada aórtica y vasos supraaórticos. Calcificaciones coronarias y stent en arterias CD y DA. No se identifican linfonodos mediastínicos mayores a 10 mm algunos linfonodos mediastínicos presentan calcificaciones. No se observa lesiones óseas infiltrativas ni destructivas. Tiroides heterogénea, con nódulos bilaterales. Ya no es evidente el nódulo sólido mamario izquierdo.
Impresión: Leve - moderado derrame pericárdico. Cardiomegalia. Ateromatosis calcificada aortocoronaria y vasos supraaórticos. Bocio nodular.